TC DE TÓRAX

ANTECEDENTES CLÍNICOS:
Obs tromboembolismo pulmonar.

DESCRIPCIÓN DE HALLAZGOS:
En el territorio vascular pulmonar no se observan defectos de llene que sugieran tromboembolismo. El tronco de la arteria pulmonar es de calibre normal, mide 28 mm. Corazón de tamaño normal. La relación VD - VI es menor de 1. Calcificaciones en la válvula aórtica. Aorta torácica de trayecto y calibre normal, con placas de ateroma complejas distribuidas principalmente en la aorta descendente. Placas de ateroma en arterias coronarias. Leve cantidad líquido pericárdico. No se observan linfonodos hiliares o mediastínicos aumentados de tamaño. Glándula tiroidea aumentada difusamente volumen. Tráquea y bronquios permeables, de calibre conservado. No se observan focos de condensación ni nódulos sospechosos. Granuloma calcificado en el pulmón izquierdo. No se observa derrame pleural. No se definen lesiones óseas sospechosas. Colelitiasis como hallazgo incidental.

IMPRESIÓN DIAGNÓSTICA:
Examen sin hallazgos sugerentes tromboembolismo pulmonar. Aterosclerosis aórtica y coronaria. Bocio. Colelitiasis como hallazgo incidental.